HALLAZGOS:
Tráquea y bronquios principales permeables. Bronquiectasia cilindrica del LID. Disminución de calibre del bronquio para el segmento apical del lóbulo superior derecho, asociada a banda parenquimatosa densa y algunos fenómenos de retracción en el parénquima, de aspecto cicatricial. No se observa imágenes de condensación. No se observa derrame pleural ni neumotórax. Grandes vasos mediastínicos de trayecto y calibre normal. Disminución de calibre de la vena yugular interna izquierda. Placas de ateroma calcificadas en aorta y plano valvular aórtico. Corazón de tamaño normal. Calcificaciones en arterias coronarias. No se observa linfonodos mediastínicos aumentados de tamaño. Cambios postquirúrgicos en esófago distal, con signos de esófago-entero anastomosis. Reservorio de quimioterapia en pared torácica anterior izquierda con catéter con extremo en vena cava superior.

IMPRESIÓN DIAGNÓSTICA:
Cambios cicatriciales en el lóbulo superior derecho, sin cambios. Ateromatosis cálcica aórtica y de arterias coronarias. Disminución de calibre de vena yugular interna izquierda, que pudiera traducir trombosis crónica.